TC de tórax

Descripción de hallazgos:
Árbol traqueo-bronquial principal permeable. Pulmones adecuadamente insuflados, sin imágenes de condensación. Pequeño nódulo de 3 mm en el segmento lateral del lóbulo medio (imagen 242), sin variaciones. No se observa otros nódulos. Superficies pleurales y pericardio sin alteraciones. Corazón de tamaño normal. Grandes vasos mediastínicos de trayecto y calibre normales. Imagen nodular quística en el mediastino prevascular, por delante de la aorta ascendente tubular, mide en 14 mm en su eje mayor que no presenta variaciones significativas. No se observa adenopatías mediastínicas, hiliares ni axilares. Calcificación puntiforme mamaria izquierda. Hemangiomas en los cuerpos vertebrales T7 y T10. Espondilosis dorsal multisegmentaria. No se observa lesiones óseas infiltrativas.

Impresión:
Muy pequeño nódulo pulmonar del lóbulo medio, de naturaleza indeterminada, estable. Lesión quística del mediastino anterior, de aspecto no agresivo.